Informe de TC de tórax
Hallazgos: Aorta torácica de calibre y trayecto conservados en todos sus segmentos, con incipiente ateromatosis Tronco de la arteria pulmonar de 28 mm de diámetro. Grandes vasos mediastínicos de trayecto y calibre normales. Corazón de tamaño normal. Stent en circunfleja. Linfonodos mediastínicos de tamaño normal. Superficies pleurales y pericardio sin alteraciones. Árbol traqueo-bronquial principal permeable. Pulmones sin imágenes de condensación ni nódulos sospechosos. Esqueleto torácico sin lesiones.
Impresión: Examen sin hallazgos de significado patológico.